TC DE TÓRAX

DESCRIPCIÓN DE HALLAZGOS:
Árbol tráqueo-bronquial principal permeable. Grandes vasos mediastínicos de trayecto y calibre normal. Pulmones bien insuflados. Presenta leve enfisema centroacinar predominante en lóbulos superiores. Persisten condensación en lóbulo inferior izquierdo, de menor tamaño que en examen previo. No se observan áreas de abscedación. Foco de condensación del lóbulo superior derecho, se observa de menor tamaño y más circunscrita. En este control se hacen evidentes pequeños focos de condensación y áreas de vidrio esmerilado peribronquiales en lóbulo inferior derecho. Derrame pleural izquierdo de menor cuantía que en examen previo y sin evidencia de encapsulamiento. Ya no se observa derrame pleural derecho. No se observa linfonodos mediastínicos aumentados de tamaño. Corazón de tamaño normal.

IMPRESIÓN:
Control de neumonia bilobar, con resolución de derrame plural derecho y disminución del izquierdo, y menor tamaño de las condensaciones descritas. Enfisema centroacinar. Aparecieron focos de bronquiolitis en lóbulo inferior derecho.